Tomografía computada de tórax

Hallazgos:
Árbol tráqueo-bronquial principal permeable. Grandes vasos mediastínicos de trayecto y calibre normal. Cateter de quimioterapia con su extremo distal en vena cava superior. Numerosos nodulos pulmonares bilaterales, muchos de los cuales han aumentado de tamaño. A mode de ejemplo: LOBULO SEGMENTO TAMAÑO PREVIO TAMAÑO ACTUAL LSD anterior 14 mm 44 mm anterior 8 mm 26 mm LM lateral 18 mm 27 mm LSI apicoposterior 13 mm 44 mm LID basal medial 22 mm 30 mm LII basal posterior 17 mm 26 mm No se observa derrame pleural. No se observa linfonodos mediastínicos aumentados de tamaño. Corazón de tamaño normal. Derrame pericárdico laminar. Mastectomía derecha.

Impresión:
Aumento de tamaño de nódulos pulmonares metastáticos. Derrame pericárdico laminar.